Informe de TC de tórax

Hallazgos:
Examen técnicamente adecuado, con buena opacificación de la arteria pulmonar y sus ramas. No se observan defectos de llene en el árbol arterial pulmonar compatibles con trombos. Tronco de la arteria pulmonar de 23 mm de diámetro. Cámaras cardiacas de tamaño conservado, con relación VD/VI < 1. Prótesis valvular aórtica. Grandes vasos mediastínicos sin alteraciones. Ateromatosis del arco aórtico y de la aorta descendente. No se observan linfonodos mediastínicos aumentados de tamaño. Superficies pleurales y pericardio sin alteraciones. Árbol traqueo-bronquial principal permeable. Algunas bronquiectasias por tracción. No se observan imágenes de condensación ni nódulos mayores a 6 mm. Opacidades reticulares subpleurales bilaterales de predominio en ambos lóbulos inferiores, sin panalización. Suturas de esternotomía continuas. Esqueleto torácico sin lesiones. Espondilosis dorsal.

Impresión:
Examen sin evidencias de tromboembolismo pulmonar. Ateromatosis aórtica. Enfermedad pulmonar intersticial con elementos de fibrosis.